Informe de TC de tórax

Descripción de hallazgos:
Árbol traqueo bronquial principal permeable. No se observan imágenes de condensación ni nódulos sospechosos. Bandas atelectásicas subsegmentarias lingulares. Superficies pleurales y pericardio sin alteraciones. Corazón de tamaño normal. Calcificaciones parietales en aorta torácica, válvula aórtica y arterias coronarias. Dilatación del tronco pulmonar, mide hasta 31 mm. Como variante anatómica la arteria vertebral izquierda nace del arco aórtico. Catéter yugular derecho con extremo distal en vena cava superior. No se observan linfonodos mediastínicos aumentados de tamaño. Cage intersomático en columna cervical. No se observan lesiones óseas destructivas en esqueleto torácico. Nódulo sólido mamario izquierdo de 8 mm, sin cambios.

Impresión:
Examen sin hallazgos de diseminación intratorácica de su patología de base. Ateromatosis cálcica aortocoronaria. Calcificaciones en válvula aórtica.